Informe de TC de tórax
Descripción de hallazgos: Árbol traqueo-bronquial principal permeable. Tubo de traqueostomía bien posicionado. Pulmones adecuadamente insuflados, sin imágenes de condensación. Opacidad pulmonar focal en vidrio esmerilado asociada a bronquiolectasias, de aproximadamente 25 mm en su diámetro mayor, ubicada en el segmento lateral del lóbulo medio. Leve enfisema paraseptal del lóbulo superior derecho. Superficies pleurales y pericardio sin alteraciones. Corazón de tamaño normal. Grandes vasos mediastínicos de trayecto y calibre normales. Ateromatosis cálcica aórtica y de vasos supraaórticos. Algunos linfonodos mediastínicos de tamaño menor a 10 mm. No se observa lesiones óseas infiltrativas. Tiroides presenta un nódulo calcificado del lóbulo derecho. Pequeña hernia hiatal por deslizamiento.
Impresión: Examen sin evidencias de diseminación intratorácica. Opacidad pulmonar focal del lóbulo medio, de naturaleza indeterminada. Se sugiere controlar. Enfisema pulmonar leve. Ateromatosis cálcica aórtica y de vasos supraaórticos. Pequeña hernia hiatal.